Descripción de hallazgos: Árbol traqueo-bronquial principal permeable. Pulmones hipoinsuflados, sin imágenes de condensación ni nódulos pulmonares mayores 5 mm de diámetro. quiste pulmonar de 9 mm de diámetro en segmento basal anterior del lóbulo inferior izquierdo. No se identifica derrame pleural. Pericardio sin alteraciones. Corazón aumentado de tamaño a expensas de sus cavidades izquierdas. Leve ateromatosis aórtica calcificada. Arteria pulmonar aumentada de calibre de 34 mm de diámetro, lo que puede ser secundario a hipertensión pulmonar. Resto de los grandes vasos mediastínicos de trayecto y calibre normales. No se observan linfonodos mediastínicos aumentados de tamaño. Esqueleto torácico con cambios degenerativos, sin lesiones traumáticas ni destructivas evidentes. En la porción visible del abdomen destaca esteatosis hepática difusa y litiasis vesicular con al menos un cálculo de aproximadamente 40 mm de diámetro.
Impresión: Cardiomegalia. Dilatación de arteria pulmonar, la cual podría ser secundaria a hipertensión pulmonar. Leve ateromatosis aórtica. Colecistolitiasis. Esteatosis hepática.